TC de tórax

Descripción de hallazgos:
Árbol traqueo-bronquial principal permeable. Bandas atelectásicas bibasales. Pulmones sin imágenes de condensación ni nódulos mayores a 4 mm. Leve enfisema pulmonar. Superficies pleurales y pericardio sin alteraciones. Corazón de tamaño normal. Ateromatosis calcificada coronaria. EL tronco de la arteria pulmonar mide 35 mm, resto de grandes vasos de tamaño y calibre normal. No se observan adenopatías mediastínicas mayores a 10 mm. Fractura con signos de consolidación en evolución en articulación costovertebral y el arco costal posterior de la 11° costilla izquierda.

Impresión diagnóstica:
Sin evidencia de diseminación torácica de su enfermedad de base. Ateromatosis coronaria. Signos de hipertensión pulmonar. Leve enfisema pulmonar. Fractura en el 11° arco costal izquierdo.